Informe de TC de tórax

Hallazgos:
Vía aérea principal permeable. Tenues opacidades en vidrio esmerilado basales posteriores, algo mayores a derecha. Retículo subpleural posterior bilateral que impresiona secundario a hipoventilación alveolar por decúbito supino. Atelectasias subsegmentarias bibasales. No se identifica focos de condensación ni nódulos pulmonares sospechosos. Superficies pleurales y pericardio sin alteraciones. Corazón levemente aumentado de tamaño. Leve cantidad líquido pericárdico. Grandes vasos mediastínicos de trayecto y calibre normales. No se observan linfonodos mediastínicos aumentados de tamaño. Esqueleto torácico sin lesiones infiltrativas. Pequeño foco de enostosis glenoideo derecho y de la cabeza humeral izquierda.

Impresión:
Tenues opacidades en vidrio esmerilado bibasales, de aspecto hipoventilatorio. Atelectasias subsegmentarias bibasales.